Hallazgos:
Tráquea y bronquios fuentes permeables, de calibre conservado. Parénquima pulmonar sin imágenes de condensación ni nódulos sospechosos mayores 3 mm. Opacidad nodular en el segmento lateral del lóbulo medio de 3 mm (imagen 143), de morfología poligonal, que puede corresponder a un linfonodo intrapulmonar. Superficies pleurales y pericardio sin alteraciones. Corazón de tamaño normal. Tronco de la arteria pulmonar de calibre normal, mide 23 mm. Aorta de trayecto y calibre conservado. No se observa linfonodos mediastínicos mayores de 10 mm. Pequeño linfonodo paracardíaco derecho de 4 mm. Esqueleto torácico sin lesiones óseas destructivas evidentes.

Impresión:
Estudio torácico sin evidencia de diseminación de primario conocido.